Tomografía computada de tórax

Hallazgos:
Artefacto por movimiento respiratorio y cardíaco. Vía aérea principal permeable. No se observa focos de condensación ni nódulos pulmonares sospechosos. No se observa derrame pleural. Superficie pleural lisa. Grandes vasos mediastínicos permeables y de calibre conservado. Corazón de tamaño conservado. No se observa derrame pericárdico. No se identifica adenopatías mediastínicas o hiliares. Esqueleto torácico sin lesiones destructivas

Impresión diagnóstica:
Sin evidencias de diseminación secundaria